Descripción de hallazgos: Se logra adecuado contraste a nivel de arteria pulmonar y sus ramas segmentarias. Se identifican defectos de llene endoluminales compatibles con trombos en rama de arteria pulmonar para segmento basal anteromedial del pulmón izquierdo Arteria pulmonar de calibre normal, mide hasta 21 mm de diámetro máximo. La relación ventrículo derecho - ventrículo izquierdo es menor a 1 y no se observa desviación del tabique interventricular hacia la izquierda. Aorta toráxica, troncos arteriales supra aorticos y arteria pulmonar de calibre normales y permeables. Corazón de tamaño normal, sin derrame pericardico. Árbol tráqueo-bronquial principal de calibre normal y permeable. Pulmones bien insuflados, presenta imágenes quisticas aereas y bulas apicales bilaterales de hasta 5 cm. No se identifican areas de condensación sugerentes de infarto. No hay derrame pleural ni neumotórax. No se observa linfonodos mediastínicos mayores a 10 mm.
Impresión: Hallazgos compatibles con tromboembolismo pulmonar agudo.